TC de tórax

Hallazgos:
Tráquea y bronquios principales permeables. En el parénquima pulmonar hay numerosos nódulos, de distribución al azar en ambos campos y distintos tamaños, los de mayor tamaño corresponden a un nódulo de 14 mm del segmento superior y uno de 19 mm en segmento basal posterior en lóbulo inferior izquierdo. Atelectasia pasiva del lóbulo inferior derecho. Derrame pleural derecho laminar. No hay derrame pericárdico. Corazón y grandes vasos mediastínicos de calibre y trayecto normal, ateromatosis calcificada de la aorta. No observo derrame pericárdico. Adenopatías mediastínicas paratraqueales inferiores, paracardiacas y subcarinales, adenopatías del hilio pulmonar derecho. No observo neumotórax.

Impresión:
Compatible con numerosos implantes secundarios pulmonares, y adenopatías mediastínicas y paracardiacas. Atelectasia del lóbulo inferior derecho.